Hallazgos: Vía aérea principal permeable. Fenómenos atelectásicos en el lóbulo inferior izquierdo. No se observa focos de condensación. Nódulo pulmonare de 4 mm en segmento posterior del lóbulo superior derecho (imagen 69). Nódulo de 7 mm en segmento basal anterior del lóbulo inferior derecho, con broncograma aéreo (imagen 118). Nódulo de 6 mm en segmento lingular inferior (imagen 132). Disminución de volumen del lóbulo medio y banda parenquimatosa con algunas calcificaciones en su segmento medial. Enfisema centrolobulillar bilateral leve. No se observa derrame pleural. Tronco de la arteria pulmonar de calibre normal. Vena cava superior permeable. Aorta permeable, de calibre conservado. Origen anómalo de la arteria subclavia derecha con trayecto retroesofágico, como variante anatómica. Corazón de tamaño normal. Calcificaciones en arterias coronarias. Linfonodos supraclaviculares derechos, y axilares derechos marcadamente aumentados de tamaño, conformando conglomerados en la región axilar, que en el plano axial tienen un diámetro máximo de 9 cm. Linfonodos mediastínicos de tamaño normal. Masa sólida retrocrural derecha de aproximadamente 25 x 15 mm. Imagen quística con contenido aéreo, de 25 mm en el mediastino medio, de pared fina ubicada adyacente al lado izquierdo de la carina y el esófago, sin demostrarse comunicación con estas estructuras por este método. Imagen esclerótica de 8 mm en el cuerpo vertebral T9, inespecífica.
Impresión: Adenopatías supraclaviculares y axilares derechas que pueden estar en contexto de síndrome linfoproliferativo. Masa sólida retrocrural derecha, de aspecto neoplásico. Nódulos pulmonares bilaterales de naturaleza indeterminada. Enfisema pulmonar. Lesión quística del mediastino medio. Ateromatosis de arterias coronarias.